Informe de TC de tórax

Antecedentes:
Seguimiento nódulo lóbulo inferior izquierdo. Se compara con examen de mayo de 2015.

Hallazgos:
Vía aérea principal permeable. No se observa focos de condensación. Ascenso del hemidiafragma derecho. Enfisema paraseptal y centrolobulillar, mayor en lóbulos superiores. Atelectasias bibasales. Nódulo triangular de 6 mm en el segmento basal lateral del lóbulo inferior izquierdo, sin cambios significativos (imagen 111). Nódulo de 4 mm en el segmento anterior de lóbulo superior izquierdo, sin cambios (imagen 62). No se observa derrame pleural. Grandes vasos mediastínicos de calibre conservado. Corazón de tamaño normal. Linfonodos mediastínicos de tamaño normal. Tiroides heterogénea. Esqueleto torácico sin lesiones destructivas.

Impresión diagnóstica:
Nódulos pulmonares izquierdos estables en tamaño. Enfisema pulmonar.